TC DE TÓRAX
HALLAZGOS: Alambre de esternotomía. En el espacio mediastínico prevascular se observa una masa hipodensa con realce heterogéneo, de aproximadamente 8 x 4 cm, con clips quirúrgicos en su interior, que invade el tronco de la arteria pulmonar y el cuerpo del esternón. Ha aparecido un foco de condensación en el lobulo superior izquierdo con componente atelectásico, cuyos limites se confunden con los bordes de la masa mediastínica. En el espesor de este foco de condensación se observa imágenes nodulares hipodensas. El árbol tráqueo-bronquial principal se observa permeable. Numerosos nódulos pulmonares bilaterales, el mayor de ellos de 3 cm a nivel del lobulo medio. Todos han aumentado su diámetro en comparación con examen previo, aunque algunos a expensas del componente necrótico central. Moderado derrame pleural izquierdo. Aorta de calibre normal., con algunas placas ateromatosas calcificadas en su pared. Puente aortocoronario. Corazón de tamaño normal. No se observa linfonodos mediastínicos aumentados de tamaño.
IMPRESIÓN: Masa en el mediastino superior de aspecto neoplásico, con signos de invasión del tronco de la arteria pulmonar y esternón. Foco de condensación del lóbulo superior izquierdo posiblemente por infiltración neoplásica. Nódulos pulmonares bilaterales compatibles con implantes secundarios. Moderado derrame pleural izquierdo .